Descripción de hallazgos:
Se logra un adecuado contraste a nivel del arteria pulmonar y sus ramas segmentarias. No se identifican defectos de llene endoluminales compatibles con trombos. Arteria pulmonar aumentada de calibre, que mide hasta 34 mm de diámetro máximo. La relación del ventrículo derecho - ventrículo izquierdo es menor a 1. No se observa desviación del tabique interventricular hacia la izquierda. Aorta torácica, troncos arteriales supraaórticos permeables, con múltiples placas calcificadas. Importante dilatación de arterias bronquiales. Corazón aumentado de tamaño de predominio la aurícula derecha. Árbol traqueo bronquial principal de calibre conservado. Disminución de volumen del lóbulo superior derecho, asociado a broquiectasias quísticas y varicosas, Bandas atelectásicas subsegmentarias del lóbulo medio, língula y ambos segmentos basales bilaterales. Engrosamiento septal de predominio en ambas bases mayor a derecha. No se observa neumotórax. Derrame pleural leve a derecha. Adenopatias hiliares derechas de hasta 20 mm.

Impresión diagnóstica:
Examen negativo para tromboembolismo pulmonar. Atelectasia cicatricial del lóbulo superior derecho. Engrosamiento septal bibasal asimétrico, que podría corresponder a edema pulmonar. Cardiomegallia. Ateromatosis aórtica. Aumento del diámetro del tronco de la arteria pulmonar, sugerente de hipertensión pulmonar.